INFORME DE TC DE TÓRAX
HALLAZGOS: Vía aérea principal permeable. Pulmones adecuadamente insuflados. No se identifica condensaciones. No han aparecido nódulos pulmonares. Superficies pleurales sin alteraciones. Corazón de tamaño normal. Pericardio sin alteraciones. Grandes vasos mediastínicos de calibre y trayecto conservados. No se observa linfonodos mediastínicos mayores de 10 mm. No han aparecido lesiones óseas agresivas ni infiltrativas.
IMPRESIÓN: Sin aparición de enfermedad torácica secundaria.